TOMOGRAFÍA COMPUTADA DE TÓRAX
DESCRIPCIÓN DE HALLAZGOS: Examen técnicamente adecuado, con buena opacificación de la arteria pulmonar y sus ramas. No se observa defectos de llene de la arteria pulmonar compatibles con trombos Tronco de arteria pulmonar de 26 mm. Cámaras cardíacas de tamaño conservado, con relación VD/VI menor a 1. Leve derrame pericárdico. By-pass coronario de LIMA a DA y stent en arterias coronarias derecha y circunfleja. Ateromatosis aortocoronaria. Restantes vasos mediastínicos de trayecto y calibre conservados. No se observa linfonodos mediastínicos aumentados de tamaño. Leve derrame pleural izquierdo. Leve aumento de densidad del tejido adiposo mediastínico anterior y subcutáneo de la pared torácica, compatible con cambios postquirúrgicos. Árbol traqueo-bronquial principal permeable. Atelectasias subsegmentarias basales del lóbulo inferior izquierdo No se observa imágenes de condensación ni nódulos mayores de 4 mm. Asas de esternotomía continuas, bien alineadas. Esqueleto torácico sin lesiones traumáticas ni infiltrativas. Pequeñas calcificaciones en el seno renal izquierdo.
IMPRESIÓN: Examen sin evidencia de tromboembolismo pulmonar. Leve derrame pericárdico y leve derrame pleural izquierdo. Ateromatosis aortocoronaria. Nefrolitiasis izquierda no obstructiva.